Descripción de hallazgos:
Árbol traqueo-bronquial principal permeable. Opacidades reticulares intralobulillares periféricas parcheadas, asociadas discreto engrosamiento septal, tenue vidrio esmerilado basal, bronquielectasias por tracción, con áreas de compromiso peribroncovascular y algunos fenómenos de panalización en las regiones anteriores de los lóbulos superiores. Estos hallazgos no presentan un evidente gradiente apico basal. Leve enfisema paraseptal bilateral. Nódulos pulmonares de 4 y 3 mm en el segmento anterior del LSD. Parénquima pulmonar sin imágenes de condensación. Corazón de tamaño normal. No se observa derrame pericárdico. Grandes vasos mediastínicos de trayecto y calibre normales. Ateromatosis calcificada de la aorta y sus ramas coronarias y troncos supraaorticos. Linfonodo paratraqueal derecho prominente de 8 mm. Linfonodos calcificados hiliares y paratraqueales derechos. No se observa derrame pleural. Esqueleto torácico sin lesiones óseas destructivas. Cambios degenerativos de la columna dorsal. Foco esclerótico en L2.

Impresión diagnóstica:
Hallazgos compatibles con enfermedad pulmonar difusa fibrosa. Por su distribución, considerar causas secundarias, p.ej. mesenquimopatía o alveolitis extrínseca. Nódulos pulmonares derechos de aspecto indeterminado. Enfisema pulmonar. Ateromatosis calcificada aortocoronaria.